Informe de TC de tórax
Hallazgos: Se ha instalado tubo de traqueostomía, impresiona bien posicionado. No se identifica lesiones áreas de condensación. Atelectasias subsegmentarias en lóbulos inferiores asociado a escaso derrame pleural. No se observa neumotórax. No se han agregado lesiones nodulares pulmonares. Corazón de tamaño normal. Ateromatosis aortocoronaria. Catéter central derecho con extremo distal en vena yugular interna ipsilateral. Grandes vasos mediastínicos y cervicales inferiores permeables y de calibre normal. No se observa signos de sangrado activo. Leve enfisema del tejido son subcutáneo con importantes cambios postquirúrgicos cervicales visibles. Cambios postquirúrgicos cervicales inferiores y en la pared torácica lateral izquierda, con aumento de volumen y densidad de las partes blandas y leve enfisema. Drenajes a nivel del lechos quirúrgicos No se han agregado lesiones óseas. Sonda enteral avanzada a estómago.
Impresión: Leve derrame pleural. Ateromatosis aortocoronaria.